Informe de TC de tórax
Hallazgos: Árbol traqueo bronquial permeable. No se observa focos de condensación. Nódulo sólido de 5 mm en el segmento lateral del lóbulo medio (imagen 242). Nódulo de 6 mm en segmento basal posterior del lóbulo inferior derecho (imagen 270). Bandas pleuroparenquimatosas apicales bilaterales, cicatriciales. Enfisema centrolobulillar leve bilateral, de predominio en lóbulos superiores. Mínimo retículo intralobulillar bilateral subpleural, asociado a tenue vidrio esmerilado bibasal. Grandes vasos de calibre y trayecto normal. Ateromatosis cálcica en vasos supraaórticos y aorta descendente. Linfonodos subaórtico y de 14 mm. Linfonodos hiliares bilaterales de hasta 7 mm. Corazón de tamaño normal. Pericardio sin alteraciones. Calcificaciones en arterias coronarias. No se observa derrame pleural. Secuelas de fracturas costales derechas
Impresión: Enfisema pulmonar leve asociado a enfermedad intersticial. Pequeños nódulos pulmonares derechos de naturaleza indeterminada. Adenopatía subaórtica y pequeñas adenopatías hiliares, inespecíficas. Ateromatosis aortocoronaria y de vasos supraaórticos.